TOMOGRAFÍA COMPUTADA DE TÓRAX

HALLAZGOS:
Tráquea y bronquios principales permeables. Se observan pequeñas opacidades nodulares pulmonares bilaterales, algunas subpleurales a derecha, que miden entre 6 y 23 mm, de morfología nodular e irregulares, marginadas por vidrio esmerilado y de distribución preferente peribroncovascular, que comprometen ambos lóbulos superiores, la língula y el lóbulo inferior derecho. Una de estas opacidades nodulares localizada en lóbulo inferior derecho (imagen 230), muestra una cavitación central y mide 13 mm. Corazón de tamaño normal. No se observa derrame pleural significativo. Pericardio fino, sin derrame. Grandes vasos mediastínicos de calibre y trayecto conservados. Placas ateromatosas hipodensas parcialmente calcificadas en aorta y en arterias subclavias, algo mayores en el cayado. Pequeñas adenopatías hiliares bilaterales, a derecha de 10 mm y a izquierdo de 12 mm. No se identifican otros linfonodos mediastínicos mayores de 10 mm. No se observan signos de neumoperitoneo, neumotórax ni colecciones mediastínicas. Esqueleto torácico periférico sin lesiones destructivas ni infiltrativas evidentes.

IMPRESIÓN DIAGNÓSTICA:
Pequeños focos de condensación nodulares bilaterales marginados por vidrio esmerilado, que dado antecedente traumático reciente, impresionan corresponder a pequeños focos contusos hemorrágicos. Adenopatías hiliares bilaterales. Ateromatosis aórtica y de troncos vasculares supraaórticos.